Tomografía computada de tórax
Hallazgos: Adecuada opacificación del tronco de la arteria pulmonar y sus ramas principales. Arteria pulmonar y sus ramas lobares y segmentarias permeables, de trayecto conservado, sin imágenes endoluminales sugerentes de trombos. La arteria pulmonar de tamaño normal, que alcanza a nivel del tronco hasta 30 mm. Corazón de tamaño normal, con relación VD/VI menor a 1. Aorta de trayecto y calibre normales, con pequeñas calcificaciones parietales. Tráquea y bronquios principales permeables. Como variante de la normalidad bronquio del lóbulo superior derecho se origina de la tráquea. No se observa linfonodos mediastínicos aumentados de tamaño. Derrame pleural bilateral, mayor a izquierda, asociado a condensación atelectásica bilateral, principalmente de todo el lóbulo inferior izquierdo. Nódulo de 4 mm en el segmento superior del lobulo inferior derecho. Catéteres venosos centrales derechos con extremos distales en vena cava superior. Sonda enteral avanzada en abdomen.
Impresión: Examen sin signos sugerentes de tromboembolismo pulmonar. Derrame pleural bilateral, mayor a izquierda con condensación atelectásica bilateral.